TC de tórax

Hallazgos:
Vía aérea principal permeable. Nódulo sólido de 6 mm en segmento anterior de lóbulo superior derecho (imagen 73). Opacidad nodular alargada de 13 mm levemente heterogénea en segmento medial del lóbulo medio (imagen 92), sin otras alteraciones parenquimatosas asociadas. No se observan imágenes de condensación. Superficies pleurales sin alteraciones. Corazón de tamaño normal. Pericardio sin alteraciones. Grandes vasos mediastínicos de trayecto y calibre normal. Placas de ateroma calcificadas en arco aórtico, aorta descendente y arterias coronarias. No se observan linfonodos mediastínicos aumentados de tamaño. Esófago distendido y con contenido líquido en su lumen. Columna vertebral con lesiones degenerativas. Esqueleto torácico sin evidencias de lesiones infiltrativas.

Impresión diagnóstica:
Pequeños nódulos pulmonares bilaterales y opacidad nodular alargada a derecha, con mayor probabilidad hallazgos benignos Ateromatosis aorto-coronaria.